Tomografía computada de tórax
Descripción de hallazgos: Árbol traqueo-bronquial principal permeable. Bronquiolectasias focales e impactaciones mucosas parcialmente calcificadas periféricas en el lóbulo inferior derecho. No se observa imágenes de condensación ni nódulos sospechosos. Pequeños nódulos calcificados bilaterales pulmonares y subpleurales, benignos. Superficies pleurales y pericardio sin alteraciones. Leve aumento de tamaño la aurícula izquierda. Grandes vasos mediastínicos de calibre normales. El tronco de la arteria pulmonar mide 27 mm. Elongación y trayecto tortuoso de vasos supraorticos. Leve ateromatosis aortica calcificada. No se observa linfonodos mediastínicos aumentados de tamaño. Adenopatías axilares izquierdas, de hasta 14 mm. Nódulo mamario izquierdo sólido de 25 x 29 mm, que contacta el plano cutáneo y que se asocia algunos nódulos satélite. Cambios degenerativos en columna dorsal multisegmentarios. Gran hernia hiatal, con fondo y parte del cuerpo gástrico intratorácico.
Impresión: Examen sin evidencias de diseminación intratorácica. Nódulo mamario izquierdo, concordante con diagnóstico de referencia, asociado a adenopatías axilares izquierdas Gran hernia hiatal. Leve ateromatosis aórtica.